HALLAZGOS: Árbol traqueo-bronquial principal permeable. Secreciones traqueales. Engrosamiento bronquial en el lóbulo inferior izquierdo, con imágenes de ocupación bronquial en el segmento lateral. Bronquiectasias aisladas en la língula hacia medial y en segmentos basales del LII. Enfisema centrolobulillar y paraseptal, mayor en la regiones medias y superiores. Nódulos de opacidades nodulares bilaterales: Nódulos de 5 mm y 3 mm en el segmento ápico-posterior del LSI (imagen 16 y 23). Nódulos de 10 mm en el segmento basal lateral del LII (imagen 88 y 84). Nódulo de 8 y 5 mm en el plano cisural del lóbulo medio (imagen 68 y 62). Nódulo de 11 mm en el segmento apical del LSD (imagen 31). Bandas parenquimatosas densas en LII y lóbulo inferior derecho. Superficies pleurales y pericardio sin alteraciones. Corazón de tamaño normal. Grandes vasos mediastínicos de trayecto y calibre normales. Ateromatosis aórtica y de arterias coronarias. Calcificaciones en el plano valvular aórtico. No se observan linfonodos mediastínicos aumentados de tamaño. Fractura por aplastamiento del cuerpo vertebral de T12. Resto del esqueleto torácico sin lesiones traumáticas ni infiltrativas evidentes. En imágenes de abdomen superior se observa colelitiasis.
IMPRESIÓN: Moderado enfisema pulmonar. Bronquiectasias basales izquierdas con impactación mucosa en la vía aérea. Nódulos pulmonares bilaterales, de naturaleza indeterminada, Ateromatosis aórtica y de arterias coronarias. Fractura por aplastamiento del cuerpo vertebral de T12. Colelitiasis. Se sugiere control en 6 meses.